Descripción de hallazgos:
Examen con buena opacificación de la arteria pulmonar y sus ramas. Persisten los defectos de llene central y dilatación en las ramas de la arteria pulmonar para la língula y el lóbulo inferior izquierdo , así como también en el tronco intermedio para el lóbulo inferior derecho con extensión hacia ramas para los segmentos basales lateral y anterior. No se identifican nuevos defectos de llene compatibles con trombos. Tronco de la arteria pulmonar mide 24 mm de diámetro. Arterias bronquiales de calibre normal. Cámaras cardiacas de tamaño conservado, con relación VD/VI < 1. No se observan signos de sobrecarga ventricular derecha ni reflujo de contraste hacia las venas hepáticas. Árbol traque-bronquial principal permeable. Ha aparecido un foco de condensación de morfología en cuña y de base pleural en el segmento basal posterior del lóbulo inferior izquierdo, con algunas áreas en su espesor de menor densidad. Resto del estudio sin cambios.

Impresión:
Condensación en segmento basal posterior del lóbulo inferior izquierdo sugerente de infarto pulmonar. Tromboembolismo pulmonar de aspecto reciente, sin signos se sobrecarga ventricular. No se han agregado imágenes sugerentes de nuevos trombos.